Tomografía computada de tórax
Hallazgos: Tráquea y bronquios permeables, de calibre normal. Parénquima pulmonar sin focos de condensación. Nódulo 4 mm en LID (imagen 98). Otro nódulo visible en el LSI de 2- 3 mm Superficies pleurales normales, sin derrame. Grandes vasos del mediastino de trayecto y calibre conservado. Corazón de tamaño normal. No se observan linfonodos hiliares o mediastínicos aumentados de tamaño. No se identifican lesiones óseas.
Impresión diagnóstica: Pequeño nódulo pulmonar derecho de naturaleza indeterminada.